TOMOGRAFÍA COMPUTADA DE TÓRAX

DESCRIPCIÓN DE HALLAZGOS:
Árbol traqueo-bronquial principal permeable. No se observan focos de condensación. Pequeño nódulo de 4 mm en el segmento apicoposterior del lóbulo superior izquierdo (imagen 86), sin cambios. No han aparecido nuevos nódulos. Atelectasias subsegmentarias en el lóbulo inferior izquierdo y lóbulo medio. No se observa derrame ni engrosamientos pleurales. Corazón de tamaño normal. No se identifica derrame pericárdico. Grandes vasos mediastínicos de trayecto y calibre normales. No se observan linfonodos mediastínicos ni hiliares aumentados de tamaño. Pequeños nódulos tiroideos derechos menores de 5 mm, sin cambios. Esqueleto torácico sin lesiones de aspecto agresivo.

IMPRESIÓN:
Estabilidad del pequeño nódulo superior izquierdo. Resto del examen sin cambios significativos que consegnar.